Tomografía computada de tórax
Hallazgos: Vía aérea principal permeable, con tubo endotraqueal a aproximadamente 15 mm de la carina. Atelectasia de los lóbulos inferiores, língula inferior y regiones posteriores de lóbulos superiores. Opacidad en vidrio esmerilado periférica en el segmento anterior de LSI, posiblemente inflamatoria. No se observa neumotórax. Moderado derrame pleural bilateral. Grandes vasos mediastínicos permeables. El tronco de la arteria pulmonar mide 30 mm. Leve aumento de tamaño de las cámaras cardíacas derechas. Moderado derrame pericárdico. Algunos linfonodos mediastínicos de esta 7 mm en la región paratraqueal inferior derecha. Catéter central derecho con extremo distal en vena cava superior. Sonda enteral avanzada a abdomen. Esqueleto torácico sin lesiones destructivas.
Impresión: Moderado derrame pleural bilateral. Atelectasia de lóbulos inferiores, língula y lóbulos superiores según lo descrito. Moderado derrame pericárdico. Cardiomegalia, con crecimiento de cavidades derechas.